Tomografía computada de tórax
Hallazgos: Árbol traqueo-bronquial principal permeable. Atelectasias subsegmentarias bibasales. No se observa nódulos pulmonares mayores de 4 mm. No se observa imágenes de condensación ni derrame pleural. Corazón de tamaño normal. Grandes vasos mediastínicos de trayecto y calibre normales. No se observa adenopatías mediastínicas ni hilares. Esqueleto torácico sin lesiones traumáticas ni infiltrativas evidentes.
Impresión: Sin evidencias de diseminación secundaria.